TC de tórax
Hallazgos: Adenopatía paratraqueal derecha en el presente control presenta un diámetro de 6 mm (imagen 83). Adenopatías paratraqueales derechas de 6 y 7 mm (imagen 118, 130) sin cambios. No observo nuevas adenopatías hiliares o mediastínicas. Ateromatosis cálcica de la aorta torácica de predominio en el segmento ascendente. Pulmones levemente hiperinsuflados, con moderado enfisema de predominio en lóbulos superiores. Opacidades centrolobulillares agrupadas en lóbulo inferior izquierdo, compatible con foco de bronquiolitis. No observo alteración de la pleura, ni en pericardio. Pequeño foco periférico de condensación en lóbulo inferior izquierdo. Cicatriz retráctil en el vértice derecho.
Impresión: Control de neoplasia, muestra leve disminución de tamaño de una de las adenopatías y estabilidad del resto de los linfonodos mediastínicos. Moderado enfisema, signos de bronquiolitis en la base pulmonar izquierda.